TC de tórax
Hallazgos: Examen artefactuado por movimiento respiratorio. Se identifican al menos tres nódulos además de los mencionados en el examen previo, en el campo pulmonar derecho, el mayor en segmento superior de lóbulo inferior de 14 mm (imagen 201), los otros de 10 mm en segmento basal anterior de lóbulo inferior (imagen 250) y de 5 mm en segmento apical de lóbulo superior (imagen 118). Además un nódulo de 3 mm basal posterior derecho. Nódulos descritos en estudio anterior sin variaciones. Imágenes aisladas de enfisema pulmonar centrolobulillar. Bandas atelectásicas basales izquierdas. No se observa derrame pleural ni pericárdico. Corazón de tamaño normal. Grandes vasos mediastínicos de trayecto y calibre normales. Calcificaciones en el cayado aórtico y aorta descendente. No se observa linfonodos mediastínicos aumentados de tamaño. Esqueleto torácico sin lesiones infiltrativas. Secuelas de fracturas de cuarto y quinto arcos costales a derecha y de quinto arco costal anterior izquierdo. Costilla cervical izquierda, como variante anatómica. Reservorio de quimioterapia en espesor de tejido subcutáneo sobre músculo pectoral mayor derecho, con extremo distal de catéter situado en vena cava superior.
Impresión diagnóstica: Aparición de nódulos pulmonares con aspecto de implantes secundarios, especialmente el de mayor tamaño. Enfisema pulmonar mínimo. Ateromatosis aórtica.